Informe de TC de tórax

Hallazgos:
Árbol traqueobronquial principal permeable. No se observan imágenes de condensación ni nódulos sospechosos. Pequeñas adherencias pleurodiafragmáticas bibasales. Superficies pleurales y pericárdica sin alteraciones. Grandes vasos mediastínicos de calibre trayecto normales. Corazón de tamaño normal. No se observan linfonodos mediastínicos aumentados de tamaño. No se observan lesiones óseas traumáticas ni destructivas. Pequeño nódulo tiroideo derecho hipodenso de 6 mm.

Impresión:
Examen sin hallazgos patológicos.